TC DE TÓRAX
DESCRIPCIÓN DE HALLAZGOS: Vía aérea principal permeable. No se observan imágenes de condensación. Han aparecido pequeñas áreas de opacidad en vidrio esmerilado de predominio peribroncovascular en lóbulos superior e inferior derechos y algunas subpleurales en lóbulo medio. El pequeño nódulo de 2 mm en lóbulo superior derecho, no muestra cambios (imagen 82). No se han agregado nódulos pulmonares sólidos de aspecto sospechoso. Opacidad pulmonar focal en el aspecto medial del segmento basal medial del lóbulo inferior derecho, sin componente sólido definido, que no ha variado significativamente de tamaño. Persisten las imágenes de incipiente fibrosis focal en el aspecto medial basal del lóbulo inferior derecho asociado a algunas bronquiolectasias, sin variación significativa y que pueden estar en contexto de contigüidad a cambios osteofíticos de la columna dorsal. Se ha agregado incipiente retículo periférico subpleural en el aspecto anterior de ambos lóbulos inferiores y lóbulo medio, inespecífico. No se observa panalización. No se observa derrame pleural. Pericardio sin alteraciones. Corazón de tamaño normal. Grandes vasos del mediastino permeables y de calibre normal. Escasas placas de ateroma parcialmente calcificadas parietales aórticas. Arteria pulmonar de 29 mm. No se han agregado adenopatías mediastínicas ni hiliares. Bocio multinodular, sin cambios. Pequeña hernia hiatal por deslizamiento sin variación. Esqueleto torácico sin lesiones de aspecto infiltrativo ni destructivo evidentes. Cambios degenerativos en columna dorsal.
IMPRESIÓN: Opacidad pulmonar focal basal derecha que se controla, sin cambios. Pequeños focos en vidrio esmerilado del campo pulmonar derecho, de posible origen inflamatorio infeccioso. Ateromatosis aórtica. Pequeña hernia hiatal. Bocio multinodular.